Tomografía computada de tórax
Hallazgos: Árbol tráqueo-bronquial principal permeable. Grandes vasos mediastínicos de trayecto y calibre normal. Pulmones bien insuflados, sin imágenes de condensación ni nódulos. No se observa derrame pleural. Algunos linfonodos paratraqueales izquierdos, subaórticos y paracardiacos visibles con un diámetro en el eje menor de hasta 9 mm. Corazón de tamaño normal.
Impresión: Linfonodos mediastínicos levemente aumentados de tamaño.